Tomografía computada de tórax

Hallazgos:
Árbol traqueo-bronquial principal permeable. Bandas atelectásicas subsegmentarias en los lóbulos inferiores. No se observan focos de condensación. Mínimo derrame pleural bilateral. Derrame pericárdico laminar. Cámaras cardíacas de tamaño normal. Aorta ascendente de 28 mm de diámetro, aorta descendente de 23 mm de diámetro, tronco de la arteria pulmonar de 27 mm de diámetro. Todos los valores en rango normal. Linfonodos mediastínicos de tamaño normal. No se observan lesiones del esqueleto torácico. Adenopatías axilares bilaterales. Derivación bilio-digestiva con escasa aerobilia.

Impresión diagnóstica:
Mínimo derrame pleural bilateral. Derrame pericárdico laminar.